Tomografía computada de tórax
Descripción de hallazgos: Árbol tráqueo-bronquial principal permeable. Tubo endotraqueal en posición baja, a 2,5cm de la carina. Grandes vasos mediastínicos de trayecto y calibre normal, permeables. Pulmones regularmente insuflados. Atelectasias en ambos lóbulos inferiores, mayor a izquierda. No se observa derrame pleural ni neumotórax. Linfonodos mediastínicos de tamaño en límite normal. Corazón de tamaño normal sin derrame pericárdico. Catéter venoso central subclavio derecho con extremo distal en aurícula derecha. Suturas metálicas en esternon continuas
Impresión diagnóstica: Atelectasias en ambos lóbulos inferiores.